HALLAZGOS: Raíz aórtica de morfología tricúspide, con calcificación moderada a severa de los tres velos. Sus medidas son: Anillo: 21,7 x 26, 1 mm. Distancia anillo coronaria derecha: 23 mm (origen en la porción sinusal). Distancia anillo - coronaria izquierda: 12 mm. Senos de Valsalva. 29 mm. Unión seno-tubular: 24 mm. Aorta ascendente: 34 mm. Mejor proyección de trabajo: RAO 11° CRAN 13° Arco aórtico de calibre normal con origen independiente para la vertebral izquierda. Ambas arterias subclavias amplias y permeables. Distancia del origen del tronco arterial braquiacefalico al anillo aortico: 9,5 cm. Moderada calcificación del arco y segmento descendente en la aorta torácica. Aorta abdominal moderadamente calcificada sin dilataciones patológicas, diámetro útil de al menos 12 mm. Ambas arterias ilíacas moderadamente calcificadas. Diámetros de segmento ilio-femoral: Derecha: Ilíaca común: 11 mm. Ilíaca externa: 10 mm. Femoral común: 9 mm. Izquierda: Ilíoaca común: 10 mm. Ilíaca externa: 9 mm. Femoral común: 7 mm. Ambas arterias ilíacas presentan tortuosidad severa y calcificación moderada a severa, sin placas ulceradas. En el abdomen las ramas tronco celíaco, arteria mesentérica superior, arterias renales presentan calcificación, sin evidencias de estenosis significativa. Mínimo derrame pleural derecho. Signos de discreto edema intersticial pulmonar. Arteria pulmonar aumentada de calibre hasta 40 mm. Crecimiento moderado de la glándula prostática.
IMPRESIÓN: Control de esclerosis calcificada de la válvula aórtica y ateroma difuso de la aorta torácica y abdominal según lo descrito. Signos de hipertensión pulmonar. Adenoma de próstata.